Descripción de hallazgos: Corazón de tamaño normal. Extenso derrame pericardico de aspecto loculado, asociado a un nivel hidroaéreo y realce de las hojas pericárdicas. Colección subdiafragmática hidroaérea de 7 cm aproximadamente medial, ubicada por encima del lobulo hepático izquierdo y adyacente a esófago distal y cardias, aparentemente comunicada al receso pericardico oblicuo y receso de la vena pulmonar inferior derecha, los que se observan además de paredes engrosadas. Grandes vasos mediastinicos sin alteraciones, salvo algunas placas calcificadas en las paredes aórticas. Se observan algunos linfonodos mediastínicos a nivel carinal de hasta 15 mm. Arbol traqueo bronquial permeable, con un tubo orotraqueal ubicado previo a la carina en su extremo distal. Existe una vía venosa central ingresando por vena subclavia con extremo en vena cava superior. Electrodos de marcapaso en ventrículo derecho. Pulmones moderadamente bien insuflados, con focos de condensación lobulillares, más evidente en el lóbulo superior derecho y más tenues en el lóbulo medio, asociados a algunas imágenes en “árbol en brote”. Derrame pleural loculado a derecha en los segmentos basales y mediales, con realce y engrosamiento de las hojas pleurales. No se observan signos de neumotórax.
Impresión diagnóstica: Colección subfrénica derecha, posiblemente comunicada a pericardio. Extenso derrame pericárdico loculado con gas. Focos de relleno alveolar aislados a derecha compatibles con focos neumónicos. Derrame pleural bilateral, loculado a derecha, de moderada cuantía, posiblemente empiema.